TC de tórax
Hallazgos: Tráquea y bronquios principales permeables. Atelectasia cicatricial parcial del lóbulo medio con gruesas calcificaciones en su espesor. Granulomas calcificados bilaterales. No se observan nódulos pulmonares sospechosos. Pequeño quiste enfisematoso en el lóbulo superior derecho. Superficies pleurales normales, sin derrame. Grandes vasos mediastínicos de trayecto normal. Dilatación de la aorta ascendente, mide 43 mm en su porción tubular. Arteriosclerosis aórtica, de troncos supraaórticos y arterias coronarias. Corazón de tamaño normal. Pericardio sin alteraciones. Linfonodos hiliares y mediastínicos de tamaño normal, con numerosos linfonodos calcificados. No se observan lesiones óseas destructivas.
Impresión: Granulomas calcificados bilaterales y atelectasia cicatricial parcial del lóbulo medio. Arterioesclerosis aórtica y coronaria. Dilatación de aorta ascendente.